INFORME DE TC DE TÓRAX
HALLAZGOS: Pulmones bien insuflados. Se identifica focos de condensación en ambos lóbulos inferiores y en el lóbulo medio, con una cavitación, localizada en este último lóbulo y que mide 7.1 cm. Esto se asocia a derrame pleural bilateral de moderada cuantía a derecha y leve a izquierda. Tras la administración de contraste se opacifica en forma adecuada la arteria pulmonar y sus ramas, sin defectos de llene sugerentes de tromboembolismo. Corazón de tamaño conservado sin derrame pericárdico. Arco aórtico de tamaño conservado, permeable al igual que sus ramas principales.
IMPRESIÓN: Focos de condensación pulmonares bilaterales localizados en ambos lóbulos inferiores y en el lóbulo medio con una cavitación en este último, lo que estaría en el contexto de neumonía cavitada. Derrame pleural bilateral moderado derecho y leve a izquierda. Examen negativo para TEP.